Informe de TC de tórax

Hallazgos:
Examen técnicamente adecuado, con buena opacificación de la arteria pulmonar y sus ramas. Imágenes lineales hipodensas con extensión parietal en la rama de arteria pulmonar para el lóbulo inferior izquierdo, con extensión al origen de las ramas segmentarias y otras imágenes similares más pequeñas en la rama para el lóbulo superior. El tronco de la arteria pulmonar dilatado, mide 32 mm, también está dilatadas las ramas principales de la arteria pulmonar y sufren amputación brusca las ramas lobares, especialmente para el lóbulo superior izquierdo. No se observa la rama lingular de la arteria pulmonar. Cámaras cardiacas con leve dilatación de la aurícula izquierda., con relación VD/VI < 1. Densa calcificación del anillo mitral. Leve cantidad líquido pericárdico. Extensas placas ateromatosas aórticas parcialmente calcificadas, particularmente en el arco aórtico hay algunas gruesas placas hipodensas ulceradas. Dilatación de arterias bronquiales que nacen desde el arco aórtico y aorta descendente proximal hasta 3,2 mm, se dirigen fundamentalmente al hilio pulmonar izquierdo. No se observan linfonodos mediastínicos aumentados de tamaño. Superficies pleurales y pericardio sin alteraciones. Árbol traqueo-bronquial principal permeable. Cambios de aspecto cicatricial en el pulmón izquierdo, particularmente una atelectasia crónica del segmento apicoposterior del lóbulo superior y en el segmento superior del lóbulo inferior. No se identifica imágenes de condensación ni nódulos sospechosos. Esqueleto torácico sin lesiones infiltrativas. Fractura de en los cuerpos vertebrales T12 y L1. Hernia hiatal por deslizamiento. Divertículos en colon descendente, sin signos de complicación.

Impresión diagnóstica:
Signos sugerentes de tromboembolismo pulmonar crónico izquierdo, según lo descrito. Dilatación de la arteria pulmonar, que puede traducir hipertensión pulmonar. Ateromatosis aórtica, con algunas placas de aspecto vulnerable en el arco aórtico. Cambios cicatriciales en el lóbulo superior izquierdo. Fracturas vertebrales dorsolumbares.